TC de tórax
Hallazgos: Atelectasia cicatricial del LSi con bronquiectasias. En la región apical se observa dos cavidades de 5.8 x 3.5 cm y otra adyacente de 2.2 cm. Bronquiectasias en el lóbulo inferior izquierdo quísticas y cilíndricas. Granulomas calcificados. Extensas áreas de disminución de la densidad del parénquima compatible con bronquiolitis obliterativa. Disminución de volumen del LSD con granulomas calcificados y opacidades en vidrio esmerilado de distribución peribronquial. También se observa disminución de densidad del parénquima en este lóbulo Desviación del mediastino al lado izquierdo. Grandes vasos mediastínicos de trayecto y calibre normal. No se observa derrame pleural. No se observa linfonodos mediastínicos aumentados de tamaño. Corazón de tamaño normal.
Impresión: Los hallazgos descritos son compatibles con secuelas parenquimatosas de tuberculosis en ambos campos pulmonares, mayor a izquierda. Cavitaciones apicales izquierdas. Con este estudio no se puede descartar actividad.